Hallazgos:
Árbol traqueo-bronquial principal permeable. No se identifican focos de condensación. Nódulos pulmonares calcificados de hasta 3 mm en el segmento superior de lóbulo inferior derecho (imagen 147) y en el segmento superior del lóbulo inferior izquierdo (imagen 111), benignos. No se identifican nódulos pulmonares sospechosos. Superficies pleurales y pericardio sin alteraciones. Corazón de tamaño normal. Grandes vasos mediastínicos de calibre y trayectos habituales. No se identifican linfonodos mediastínicos mayores de 10 mm. Esqueleto torácico sin lesiones infiltrativas.

Impresión diagnóstica:
Examen sin evidencias de diseminación torácica de primario conocido.